HALLAZGOS: Árbol traqueo-bronquial principal permeable. Tubo endotraqueal con extremo distal a 70 mm de la carina. Persisten opacidades parcheadas bilaterales, las que impresionan mantener similar cantidad y distribución, pero de menor densidad respecto a examen previo. No se han agregado nuevos focos de condensación. Corazón de tamaño normal. No se observa derrame pericárdico. Grandes vasos mediastínicos de trayecto y calibre normales Adenopatías paratraqueales, subcarinales y subaórticas de hasta 11mm., sin variaciones significativas. Leve derrame pleural derecho y laminar a izquierda. Esqueleto torácico sin lesiones óseas destructivas. Línea venosa central yugular derecha, con extremo distal en vena cava superior. Sonda enteral con extremo distal en estomago.
IMPRESIÓN DIAGNÓSTICA: Parcial resolución de las opacidades multifocales bilaterales. Tubo endotraqueal en posición alta. Resto del examen sin variaciones significativas.